Tomografía computada de tórax

Hallazgos:
Marcapasos en hemitórax superior izquierdo con extremo distal en VD. Árbol traqueo-bronquial principal permeable. No se observan focos de condensación ni nódulos pulmonares sospechosos. Opacidades lineales bibasales. Pequeñas placas pleurales derechas parcialmente calcificadas, una de ellas ubicada en la superficie diafragmática de la pleura. Corazón aumentado de tamaño, con dilatación auricular bilateral y ventricular izquierda. Grandes vasos mediastínicos de calibre normal, permeables. Tiroides levemente aumentada tamaño. Esófago de grosor conservado, con contenido aéreo y líquido. Dilatación del hiato con ascenso principalmente de contenido adiposo, sin cambios inflamatorios ni colecciones adyacentes.

Impresión:
Hernia hiatal sin signos de complicación. Cardiomegalia. Placas pleurales derechas parcialmente calcificadas que podrían estar en contexto de exposición al asbesto.